INFORME DE TC DE TÓRAX

HALLAZGOS:
Vía aérea central permeable. En este control las múltiples áreas con atenuación en vidrio esmerilado bilaterales presentan predominio en lóbulo medio y en ambos lóbulos inferiores, con significativa disminución de su extensión en lóbulos superiores. Persiste el engrosamiento septal liso asociado. En el segmento posterior del lóbulo superior derecho persiste la imagen de condensación irregular y retráctil, asociada a disminución de volumen. El foco de condensación masiforme, ubicado en el segmento basal posterior del lóbulo inferior izquierdo, no muestra cambios significativos. Nódulo sólido de bordes espiculados en el segmento apicoposterior del lóbulo superior izquierdo sin cambios. Leve derrame pleural y atelectasia pasiva basal izquierda. Grandes vasos mediastínicos de calibre y trayecto conservados. Catéter epicutáneo derecho, con extremo distal en atrio derecho. Corazón de tamaño normal. . No se identifica derrame pericárdico. Adenopatías hiliares bilaterales hasta 12 mm. Esqueleto torácico sin lesiones infiltrativas. Resto sin cambios.

IMPRESIÓN:
Múltiples imágenes en vidrio esmerilado bilateral, que han variado en cuanto a su localización, predominando actualmente el compromiso del lóbulo medio y en bases pulmonares, con resolución significativa en lóbulos superiores. Esto plantea el diagnóstico de hemorragia alveolar. Nódulos pulmonares bilaterales y focos de condensación basal izquierdo y del lóbulo superior derecho, sin variaciones significativas. Considerar también dentro de las posibilidades un origen secundario a vasculitis.